Tomografía computada de tórax

Hallazgos:
Se obtuvo adecuada representación del territorio arterial pulmonar con la inyección de medio de contraste endovenoso. El tronco de la arteria pulmonar es de calibre normal. Se observa adecuada permeabilidad a este nivel secundario. No se encontró defecto de llene sugerente de trombo. Árbol traqueo bronquial principal permeable. Bandas parenquimatosas densas con disminución de volumen, con aspecto de atelectasias en segmentos basales de ambos lóbulos inferiores mayor a derecha, lóbulo medio. Mínimo derrame pleural bilateral. Las regiones atelectásicas descritas presentan realce tras la inyección de contraste, por lo que no impresiona corresponder a infartos pulmonares. Corazón de tamaño normal. No observo alteraciones pericárdicas. La aorta torácica es de calibre normal. En los cortes que incluyen abdomen se advierte una lesión focal hepática de 4 cm en el segmento VI, con llene periférico discontinuo progresivo tras la inyección de medio de contraste compatible con un hemangioma. Hemangioma hepático.

Impresión diagnóstica:
Sin evidencias de trombo embolismo pulmonar actual. Atelectasias en ambos lóbulos inferiores.